TC de tórax

Descripción de hallazgos:
Importante artefacto de movimiento, mayor hacia las bases pulmonares que limita la evaluación. En este contexto no se identificaron defectos de llene categóricos en el árbol arterial pulmonar hasta el nivel segmentario sugerentes de tromboembolismo. Menor representación progresiva del medio de contraste hacia algunas ramas subsegmentarias distales en ambos campos pulmonares, que impresionan corresponder a artefactos de flujo. Cámaras cardíacas de tamaño conservado, con adecuada relación VD / VI. Tenues calcificaciones en vasos coronarios. Tronco de la arteria pulmonar de calibre normal. Aorta torácica de calibre y trayecto conservados, con algunas placas parietales calcificadas en el arco y en segmento descendente. Troncos vasculares supraaórticos permeables. Como variante se identifica una arteria subclavia derecha aberrante de curso retro esofágico, la cual presenta una pequeña placa ateromatosa mixta irregular y ulcerada. Tejido adiposo mediastínico adyacente sin cambios inflamatorios evidentes ni colecciones. No se observa derrame pleural ni pericárdico. No se identifican adenopatías mediastínicas. Linfonodos calcificados mediastínicos e hiliares izquierdos Vía aérea central principal permeable. No se observan focos de condensación ni nódulos mayores de 5 mm. Atelectasias bilaterales, mayores hacia las bases. Esqueleto torácico sin lesiones agresivas evidentes. Cambios degenerativos en columna dorsal.

Impresión diagnóstica:
Estudio limitado parcialmente, sin imágenes categóricas de tromboembolismo pulmonar. Ateromatosis aortocoronaria y de vasos supraaórticos, identificando una placa ulcerada en arteria subclavia derecha aberrante.